TC de tórax

Hallazgos:
Vía aérea principal permeable. Leve engrosamiento difuso de las paredes bronquiales. No se observa focos de condensación ni nódulos pulmonares mayores de 4 mm. Dos pequeños nódulos calcificados a derecha, benignos. Leve enfisema pulmonar paraseptal y centrolobulillar. Tenue patrón en mosaico pulmonar bilateral, inespecífico. No se observa derrame pleural. Grandes vasos mediastínicos permeables y de calibre conservado, con placas de ateroma parietales aórticas parcialmente calcificadas. Corazón de tamaño normal. No se identifica adenopatías mediastínicas. Hernias diafragmáticas posteriores con contenido adiposo. Nódulo con calcificaciones gruesas en el lóbulo tiroideo derecho de 8 mm. Esqueleto torácico sin lesiones destructivas.

Impresión:
Sin evidencias de diseminación secundaria. Enfisema pulmonar. Ateromatosis aórtica. Nódulo tiroideo derecho.